Tomografía computada de tórax
Hallazgos: Arbol traqueobronquial principal permeable. Grandes vasos mediastínicos de trayecto y calibre normal. Colección pleural hidroaerea apical derecha, de 9,8 x 9,6 x 10,4 cm con algunas imágenes densas en su interior compatibles con sutura. Además se observan a opacidades parcheadas en el lóbulo superior derecho con algunas imágenes en “árbol en brote”. Leve enfisema centrolobulillar y paraseptal. Atelectasia y bronquiectasias del segmento superior del lóbulo inferior derecho. Impactación mucosa del bronquio en segmento basal posterior izquierdo. Broncocele basal posterior izquierdo, sin cambios respecto de examen previo. Bulas apicales a izquierda de hasta 25 mm, sin cambios respecto a examen previo. Opacidad lineal retráctil, con aspecto de sutura adyacente al segmento celular del lóbulo superior izquierdo, sin cambios respecto a examen previo. No se observa derrame pleural. Aumento del tamaño de linfonodos mediastínicos, cervicales bajos, de hasta 18 mm paratraqueal derecho. Corazón de tamaño normal. No se observa derrame pericárdico.
Impresión: Gran colección pleural hidroaerea apical derecha, asociada a opacidades parcheadas en el lóbulo superior derecho e imágenes en “árbol en brote”, compatible con bronconeumonia. Resto del examen sin cambios.